Tomografía computada de tórax

Hallazgos:
Árbol traqueo-bronquial principal permeable. No se observan imágenes de condensación. Pequeños nódulos pulmonares de 4 mm sin cambios respecto a examen previo. Opacidades lineales de aspecto atelectásico asociado leve dilatación bronquial en el lóbulo superior izquierdo, que impresiona en el contexto de una neumonia en resolución. Escasos elementos intersticiales adyacente a los senos costofrénicos, sin cambios al comparar con estudio anterior. Superficies pleurales y pericardio sin alteraciones. Corazón de tamaño normal Aorta de trayecto y calibre normal con calcificaciones en su segmento ascendente, arco aórtico, descendente y ramas supra-aórticas. Coronarias con calcificaciones parietales. Restos grandes vasos mediastínicos de trayecto y calibre normales No se observan linfonodos mediastínicos aumentados de tamaño Tiroides de tamaño normal Esqueleto torácico con cambios degenerativos. Lesiones traumáticas antiguas en séptimo y octavo arco costal posterior. No se observan lesiones líticas

Impresión:
Pequeños nódulos pulmonares sin cambios respecto a examen previo. Bandas atelectásicas y leve dilatación bronquial de aspecto residual en el lóbulo superior izquierdo que impresiona en el contexto de una neumonia en vías de resolución. Ateromatosis aórtica